Informe de TC de tórax
Descripción de hallazgos: Tráquea y bronquios principales permeables, de calibre normal. Bronquiectasias en segmentos basales de ambos lóbulos inferiores. Parénquima pulmonar de estructura normal sin focos de condensación. Enfisema centrilobular bilateral. Pequeños focos de vidrio esmerilado subpleurales en pulmón izquierdo. No se observa derrame pleural. Multiples nodulos pulmonares de menos de 4 mm. bilaterales, sin variación. Nódulo de 7 mm en segmento lingular superior, en estudio previo media 6 mm. Nodulo de 3 mm an segmento apicoposterior del LSI, no evidente en estudio previo. Foco de opacidades agrupadas en árbol en brote en el LSI. Estables desde control previo, que pueden representar embolia arteriolar tumoral. Grandes vasos de trayecto normal. La aorta presenta calcificaciones parietales en el arco y en el segmento descendente. Mide 36 mm en el segmento ascendente y 27 mm en el descendente. Placa en el origen de la subclavia derecha, con estenosis moderada. El tronco de la arteria pulmonar presenta diámetro normal, mide 27 mm. Corazón de tamaño normal. Pericardio sin alteraciones. Linfonodos mediastínicos, hiliares y parietales normales.
Impresión diagnóstica: Múltiples nódulos pulmonares, la mayoría estables, uno de ellos en el segmento lingular superior ha aumentado de tamaño, y uno en el LSI ha aparecido.